Tomografía computada de tórax

Hallazgos:
Árbol traqueo-bronquial principal permeable. Se identifica masa sólida pulmonar posterior derecha, de brodes netos que compromete y destruye los arcos costales posterioes 6, 7 y 8 con extensión al plano muscular de la pared torácica, mide 97 x65 mm, una segunda lesión con nivel hidroaéreo, antero medial a la masa mide 83 x 68 mm. Ambas presentan realce heterogéneo, de predominio periférico. Engrosamiento pleural postero-superior izqueirdo, con un nódulo de 16 x 10 mm. Múltiples nódulos sólidos, en vidrio esmerilado y mixtos de hasta 13 mm en ambos pulmones. Corazón de tamaño normal. Grandes vasos mediastínicos de trayecto y calibre normales. Múltiples adenopatías paratraqueales, hiliares , subcarinales, cervicales bajas y axilares la mayor de 18 mm paratraqueal superior derecha. Lesiones nodulares en el plano muscular lateral de la pared torácica derecha, compatibles con metástasis.

Impresión:
Masas pulmonares derechas de aspecto neoplásico, compatible con diagnóstico de referencia, una de ellas con nivel hidroaéreo y asociado a múltiples nódulos compatibles con metástasis en ambos pulmones. Moderado derrame pleural derecho Adenopatías mediastínicas, cervicales y axilares. Lesiones nodulares en las partes blandas de la pared torácica. Fracturas costales en hueso patológico.